TC de tórax

Hallazgos:
Vía aérea principal permeable. Masa quística de 46 por 35 mm en LSD, con calcificación en su interior, de mayor tamaño que en TC previo. Entre la masa y el pulmón se visualiza pulmón atelectasiado con broncograma mucoso secundario a obstrucción de bronquio subsegmentario determinado por el crecimiento de la masa. Varios nódulos bilaterales, el mayor de ellos de 7mm. en LM (img.73), sin cambios respecto a TC previa. Nódulos calcificados de 10 mm en segmento basal lateral derecho y de 8 mm. (img.84) en segmento basal posterior derecho (img 84) Engrosamiento pleural latero-posterior izquierdo calcificado de 7 mm. de grosor. No se observa derrame pleural. Superficie pericárdicas normales. Corazón de tamaño aumentado. En ápice de ventrículo izquierdo disminución de grosor de pared y dilatación focal de esta. Calcificaciones coronarias y aórticas. Grandes vasos mediastínicos de calibre y tamaño normal. La arteria carótida izquierda, nace del tronco braquicefálico derecho. El tronco de la arteria pulmonar mide 30 mm y la aorta ascendente mide 40 mm. Adenopatías mediastínicas paratraqueales superior e inferior, pre-vasculares, paraaórtico e hiliares. La mayor de ellas subcarinal de 14 mm. de diámetro. Nódulo tiroideo ha aumentado de tamaño, actualmente mide 31 mm (antes media 24mm) Dilatación de vía biliar, con contenido denso.

Impresión diagnóstica:
Masa quística pulmonar de LSD con lento crecimiento desde 2013, el diagnostico diferencial incluye broncocele y quiste hidatídico. Aneurisma de ventrículo izquierdo. Nódulos pulmonares bilaterales persistentes. Nódulo tiroideo derecho. Dilatación de vía biliar, a valorar con ultrasonido.